TC de tórax

Hallazgos:
Árbol tráqueo-bronquial principal permeable. Grandes vasos mediastínicos de trayecto y calibre normal. Pulmones bien insuflados, sin sombras de condensación. Nódulo sólido de 3 mm en el segmento apicoposterior del lobulo superior izquierdo. Nódulo sólido periférico de 2 mm en el segmento apicoposterior del lobulo superior izquierdo. Nodulo en vidrio esmerilado de 4 mm en el segmento superior del lobulo inferior derecho. No se observa derrame pleural. No se observa linfonodos mediastínicos aumentados de tamaño. Corazón de tamaño normal.

Impresión diagnóstica:
Sin evidencias de enfermedad pulmonar difusa. Pequeños nodulos pulmonares de naturaleza indeterminada.